TC de tórax

Hallazgos:
Vía aérea principal permeable. No se observa focos de condensación ni nódulos pulmonares mayores a 4 mm. Atelectasias subsegmentarias bi basales. Superficies pleurales y pericardio sin alteraciones. Grandes vasos mediastínicos y vasos supra aórticos permeables en sus segmentos visualizados. El tronco de la arteria pulmonar mide 22 mm. Ateromatosis cálcica del arco aórtico y de la aorta descendente, no significativa. También se observa ateromatosis cálcica de arterias coronarias, arteria braquiocefálica y en la porción proximal de ambas subclavias, de mayor compromiso a izquierda la cual ejerce una estenosis significativa en la raíz de esta última. Las venas yugulares, subclavias y pulmonares se encuentran permeables, sin trombos en su interior ni evidencia de estenosis. Catéter venoso derecho, con extremo distal en aurícula derecha, insinuado en vena cava inferior. Corazón aumentado de tamaño en la aurícula izquierda. Calcificaciones en el anillo de la válvula mitral. No se observan adenopatías mediastínicas ni hiliares. No se observa lesiones traumáticas ni destructivas en el esqueleto óseo visualizado. Nódulo tiroideo derecho calcificado.

Impresión diagnóstica:
Retornos venosos sistémicos permeables. Atelectasias subsegmentarias bi basales. Ateromatosis cálcica de la aorta, arterias coronarias y arterias supra-aórticas. Estenosis significativa de la subclavia izquierda en su origen.